DESCRIPCIÓN DE HALLAZGOS: Árbol tráqueo-bronquial principal permeable. Grandes vasos mediastínicos de trayecto y calibre normal. No se observa masas mediastinicas. Pulmones bien insuflados, sin sombras de condensación . Nódulo periférico de 2 mm de diámetro en el segmento superior del lobulo inferior izquierdo. Nodulo calcificado de 3 mm en el segmento basal posterior del lobulo inferior izquierdo. No se observa linfonodos mediastínicos aumentados de tamaño. Corazón de tamaño normal.
IMPRESIÓN: Pequeño nódulo pulmonar de naturaleza indeterminada en el lobulo inferior izquierdo. Nodulo pulmonar calcificado de aspecto benigno.